DESCRIPCIÓN DE HALLAZGOS: Árbol tráqueo-bronquial principal permeable. Pequeños focos de condensación periférica subpleural bilateral, más marcadas a derecha, asociada opacidades periféricas en vidrio esmerilado. Nódulo de 7 mm en el lóbulo medio (imagen 171). Otros dos nódulos de 4 y 5 mm en el en mismo lóbulo. Superficies pleurales y pericardio sin alteraciones. No se observa derrame pleural. Corazón de tamaño normal. Grandes vasos mediastínicos de trayecto y calibre normal. Ateromatosis del arco aórtico. No se observa linfonodos mediastínicos aumentados de tamaño. Espondilosis dorsal.
IMPRESIÓN: Pequeños foco de condensación y opacidades en vidrio esmerilado periféricas bilaterales, hallazgos indeterminados para neumopatía COVID-19. Nódulo pulmonar del lóbulo medio, inespecífico. Ateromatosis del arco aórtico. Espondilosis dorsal.